INFORME DE TC DE TÓRAX
HALLAZGOS: Tráquea y bronquios permeables. Atelectasia aspecto cicatricial, con calcificaciones en su espesor en el segmento apicoposterior del lóbulo superior izquierdo. Severo derrame pleural derecho con engrosamiento pleural asociado de contorno liso, sin evidentes imágenes nodulares. Atelectasia pulmonar derecha secundaria, mayor en el lóbulo medio y lóbulo inferior. Aorta y arteria pulmonar de trayecto y calibre conservado. Placas de calcio la ateroma en la pared aórtica. Corazón de tamaño normal. Leve derrame pericárdico. Adenopatía subaórtica izquierda de 10 mm. No se observan adenopatías cervicales inferiores y/o axilares. Tiroides de menor tamaño que lo habitual con un pequeño nódulo de 7 mm en el lóbulo izquierdo. Estructura ósea sin lesiones destructivas o infiltrativas.
IMPRESIÓN DIAGNÓSTICA: Severo derrame pleural derecho. Atelectasia parcial del pulmón derecho secundaria. Leve derrame pericárdico. Aterosclerosis aórtica.